TC DE TÓRAX

HALLAZGOS:
Examen técnicamente adecuado, con buena opacificación de la arteria pulmonar y sus ramas. No se observan defectos de llene en el árbol arterial pulmonar que sugieran trombos. Tronco de la arteria pulmonar de 25 mm de diámetro. Cámaras cardiacas de tamaño conservado, con relación VD/VI < 1. Grandes vasos mediastínicos sin alteraciones. Placas calcificadas marginales aórticas, coronarias y de troncos supraaórticos. Calcificaciones en el anillo valvular mitral y aórtico. Adenopatía paratraqueal superior derecha de 16 x 12 mm. No se identifican otros linfonodos mediastínicos aumentados de tamaño. Derrame pleural bilateral, de leve cuantía a izquierda y moderado a derecha. Placas pleurales calcificadas apical izquierda y basal izquierda en relación al diafragma. Pericardio fino. Árbol traqueo-bronquial principal permeable, parcialmente caracterizable este estudio en espiración. Pulmones sin imágenes de condensación. Opacidad en banda atelectásica en el lóbulo inferior izquierdo. Atelectasia casi completa del lóbulo inferior derecho. Engrosamiento del intersticio axial y periférico con imágenes en vidrio esmerilado en ambos campos pulmonares, sugerentes de congestión. Osteopenia difusa. Esqueleto torácico sin lesiones infiltrativas evidentes. Calcificación de ligamento longitudinal común anterior. Dispositivo marcapasos pectoral derecho, con electrodos ubicados en cavidades derechas. Hígado de menor tamaño, contornos nodulares y prominencia del caudado. Aumento de densidad del tejido adiposo subcutáneo de la pared toracoabdominal.

IMPRESIÓN DIAGNÓSTICA:
Examen sin evidencias de tromboembolismo pulmonar. Ateromatosis aortocoronaria y de troncos supraaórticos. Calcificación del anillo valvular mitral y la válvula aórtica. Adenopatía paratraqueal superior derecha, inespecífica. Signos de congestión pulmonar. Atelectasia del lóbulo inferior derecho y bandas atelectásicas basales a izquierda. Derrame pleural bilateral, de leve cuantía izquierda y moderada a derecha. Placas pleurales calcificadas a izquierda. Signos de daño hepático crónico. Signos de edema subcutáneo en la pared abdominal y torácica.